TC de tórax
Hallazgos: Examen con artefacto de movimiento respiratorio que limita parcialmente el examen, en este contexto se obtiene adecuada opacificación de la arteria pulmonar y de sus ramas segmentarias, no identificando defectos de llene compatibles con trombos en las ramas evaluables. Grandes vasos mediastínicos de calibre normal, permeables. Algunas placas ateromatosas en región sinusal aórtica. El tronco de la arteria pulmonar mide 27 mm. Corazón de tamaño normal, con relación VD/VI menor a 1. Calcificaciones coronarias. Pericardio fino, sin derrame. Superficies pleurales sin alteraciones. Vía aérea principal permeable. Pulmones hipoinsuflados, con bandas atelectásicas bilaterales y escasas opacidades en vidrio esmerilado de aspecto hipovenbtilatorias. No se observan linfonodos mediastínicos mayores de 10 mm. Linfonodos periesofágicos inferiores de hasta 7 mm. No se identifican lesiones óseas de aspecto agresivo.
Impresión diagnóstica: Examen sin evidencia de tromboembolismo pulmonar en este estudio limitado. Ateromatosis aórtica y coronaria.